Tomografía computada de tórax
Hallazgos: Aorta torácica permeable, de calibre y trayecto conservados en todos sus segmentos, sin flap de disección ni aneurismas. Válvula aórtica tricúspide de velos finos no calcificados. Medidas de la aorta: Anillo valvular aórtico: 22,5 mm. Porción sinusal: 40 mm. Unión sinotubular: 29,6 mm. Aorta ascendente proximal: 33,9 mm. Aorta ascendente distal: 31,5 mm. Arco aórtico transverso: 23,7 mm. Arco aórtico distal: 23,5 mm. Istmo: 21,5 mm. Aorta descendente: 20,4 mm. Aorta infradiafragmática: 21,8 mm. Aorta a la altura del tronco celíaco: 21,6 mm. Aorta de altura la arteria mesentérica superior: 18,9 mm. Aorta a la altura de las arterias renales: 16,4 mm. Aorta infrarrenal: 13,9 mm. Tronco de la arteria pulmonar de 32,9 mm de diámetro. Corazón de tamaño normal. Linfonodos mediastínicos de tamaño normal. Superficies pleurales y pericardio sin alteraciones. Árbol traqueo-bronquial principal permeable, no se observan focos de condensación ni nódulos pulmonares de carácter sospechoso. Esqueleto torácico sin lesiones traumáticas ni infiltrativas evidentes. Foco de enostosis en el aspecto lateral del 5° arco costal derecho. Aumento del tamaño tiroideo. En los cortes del hemiabdomen superior se identifican dos lesiones hepáticas de aspecto quístico en el lóbulo derecho de hasta 9 mm. Clips quirúrgicos en el lecho vesicular.
Impresión: Aumento del diámetro del tronco de la arteria pulmonar. Leve dilatación de la raíz aórtica con diámetro máximo 40 mm Bocio tiroideo. Quistes hepáticos.